Hallazgos:
Árbol tráqueo-bronquial principal permeable. Atelectasia parcial del lóbulo superior derecho y lóbulo medio, comprometiendo principalmente el segmento posterior y el segmento medial, respectivamente. Atelectasia subsegmentaria en el segmento anterior del lóbulo superior izquierdo. Cambios post quirúrgicos en la cúpula frénica izquierda y pequeña lobulación posterior de ésta. Hidroneumotórax izquierdo de leve cuantía. Leve derrame pleural derecho. Corazón de tamaño normal. Grandes vasos mediastínicos de trayecto y calibre normal. No se observa linfonodos mediastínicos aumentados de tamaño. Enfisema de partes blandas del cuello y del aspecto posterolateral izquierdo de la pared torácica.

Impresión diagnóstica:
Hidroneumotórax izquierdo leve, Leve derrame pleural derecho. Atelectasia parcial de lóbulo superior derecho y lóbulo medio.